TC de tórax

Descripción de hallazgos:
Examen limitado por artefacto de movimiento, sin embargo, con buena opacificación de la arteria pulmonar y sus ramas. Defecto de llene compatible con trombo de la rama para el segmento basal anteromedial del lóbulo inferior izquierdo. Tronco de la arteria pulmonar dilatadado, mide 35 mm de diámetro. Cardiomegalia a expensas de cámaras cardíacas derechas, con relación VD/VI > 1. Restantes grandes vasos mediastínicos sin alteraciones evidentes. Ateromatosis calcificada aorto-coronaria. Calcificaciones en el plano del anillo valvular mitral. Linfonodos mediastínicos paratraqueales, subcarinales y subaórticos aumentados en número, menores de 10 mm en el eje menor. Derrame pleural bilateral, laminar a izquierda y leve a derecha. Pericardio sin alteraciones. Árbol traqueo-bronquial principal permeable. Áreas de relleno alveolar parcheadas en ambos lóbulos superiores de predominio en segmento apicoposterior izquierdo. Se asocia a nódulos centrolobulillares algunos con morfología en árbol en brote, especialmente en el segmento posterior del LSD, língula y basal lateral izquierdo. Nódulo sólido de 9 mm en el segmento apical del lóbulo superior derecho. Atelectasias subsegmentarias en LM, língula y bibasales. Nódulo tiroideo derecho, de aproximadamente 8 mm. Cambios degenerativos en columna dorsal.

Impresión:
Hallazgos sugerentes de tromboembolismo pulmonar en la rama para el segmento anteromedial del lóbulo inferior izquierdo asociado a signos de sobrecarga ventricular derecha. Signos sugerentes de hipertensión pulmonar. Derrame pleura bilateral, mayor a derecha. Áreas de relleno alveolar y nódulos centro lobulillares en morfología de árbol en brote bilaterales,que pueden estar en contexto inflamatorio-infeccioso. Nódulo pulmonar sólido apical derecho, de naturaleza indeterminada. Se sugiere controlar. Ateromatosis calcificada aorto-coronaria Nódulo tiroideo derecho, que se sugiere evaluar con ultrasonido.